Hallazgos: Vía aérea central permeable. No se observan focos de condensación ni nódulos mayores de 6 mm. Superficies pleurales sin alteraciones. Corazón de tamaño normal. No se observa derrame pericárdico. Grandes vasos mediastínicos de trayecto y calibre normales. No se observa adenopatías mediastínicas, hiliares ni axilares. Fracturas antiguas conocidas por aplastamiento de T7, trabecular de la plataforma superior de T6 y de la apófisis transversa izquierda de L1 estables. No se observan nuevas fracturas.
Impresión diagnóstica: Examen sin evidencia de traumatismo torácico agudo. Fracturas antiguas dorsolumbares estables.